TOMOGRAFÍA COMPUTADA DE TÓRAX

HALLAZGOS:
Árbol traqueo-bronquial principal permeable. No se observa focos de condensación ni nódulos pulmonares mayores a 5 mm. No se observa derrame pleural ni pericárdico. Corazón de tamaño normal. Grandes vasos mediastínicos de calibre y trayecto conservado. No se observa linfonodos hiliares ni mediastínicos mayores de 10 mm. El linfonodo mediastínico prevascular descrito en examen previo mide 7 mm y no ha variado significativamente. Esqueleto torácico sin lesiones traumáticas ni infiltrativas.

IMPRESIÓN:
Examen sin evidencias de diseminación intratorácica de primario conocida.